Tomografía computada de tórax

Hallazgos:
Aorta torácica de calibre y trayecto conservados en todos sus segmentos. No se identifican flaps de disección, lesiones ulceradas o hematomas parietales espontáneamente hiperdensos en la fase sin contraste. El resto de los grandes vasos mediastínicos son también de trayecto y calibre habitual. Tronco de la arteria pulmonar de 18 mm de diámetro. Corazón de tamaño normal. Linfonodos mediastínicos de tamaño normal. Superficies pleurales y pericardio sin alteraciones. Árbol traqueo-bronquial principal permeable. Pulmones adecuadamente insuflados, sin imágenes de condensación ni nódulos mayores de 5 mm. Esqueleto torácico sin lesiones de aspecto agresivo.

Impresión:
Estudio de aorta sin hallazgos de significado patológico.